TC DE TÓRAX

DESCRIPCIÓN DE HALLAZGOS:
Tráquea y bronquios permeables, de calibre conservado. Secreciones en bronquio para el lóbulo medio. Atelectasia completa del lóbulo medio con broncograma aéreo. Atelectasia subsegmentaria en la língula. Bandas atelectásicas basales posteriores derechas. No se observan nódulos sospechosos. Superficies pleurales normales. Grandes vasos de trayecto y calibre conservado. Placas de ateroma calcificadas en la pared aórtica. Corazón de tamaño normal. Pericardio sin alteraciones. Linfonodos hiliares y mediastínicos de tamaño normal.

IMPRESIÓN:
Atelectasia del lóbulo medio asociado a secreciones en el bronquio principal para este lóbulo. Atelectasia parcial lingular inferior y bandas atelectásicas basales posteriores derechas. Ateroesclerosis aórtica.